Hallazgos: Vía aérea principal permeable. No se observa focos de condensación ni nódulos sospechosos. No se identifica neumotórax ni derrame pleural. Grandes vasos mediastínicos de calibre conservado. Corazón de tamaño normal, sin derrame pericárdico. Esqueleto torácico sin evidencia de lesión traumática o destructiva. Disminución difusa de la densidad hepática. Pequeñas calcificaciones esplénicas, de aspecto granulomatoso.
Impresión diagnóstica: Esteatosis hepática difusa.